Informe de TC de tórax

Hallazgos:
Árbol traqueo-bronquial principal permeable. Atelectasias subsegmentarias basales. No se observan focos de condensación ni nódulos mayores a 4 mm. Superficies pleurales y pericardio sin alteraciones. Corazón de tamaño normal. Grandes vasos mediastínicos de trayecto y calibre normales. El tronco de la arteria pulmonar mide 21 mm, la raíz de la Aorta mide 28 mm. Ateromatosis calcificada a nivel del cayado aórtico y vasos supraaorticos. No se observan linfonodos mediastínicos aumentados de tamaño. Esqueleto torácico sin lesiones. Nódulo tiroideo izquierdo de 18 mm que se proyecta al mediastino.

Impresión:
Aterosclerosis aórtica. Nódulo tiroideo izquierdo.